DESCRIPCIÓN DE HALLAZGOS:
Examen con adecuada opacificación del tronco de la arteria pulmonar. Ramas derecha e izquierda de la arteria pulmonar presentan un realce subóptimo en este estudio. Artefactos de movimiento en gran parte ambos campos pulmonares, lo que disminuye la calidad de la imagen. No se observan defectos de llene en el tronco de la arteria pulmonar, sus ramas principales y porciones proximales de arterias segmentarias, compatibles con trombos. Dilatación del tronco de la arteria pulmonar, que mide 31 mm de diámetro. Cámaras cardiacas de tamaño conservado, con relación VD/VI < 1. Vena cava superior disminuida de calibre, de aspecto secuelar y similares características respecto examen anterior. Resto de los grandes vasos mediastínicos sin cambios significativos Adenopatías prevascular y paratraqueal superior derechas, de hasta 11 mm y subcarinales de 12 mm. No se observa derrame pleural ni pericardico. Foco de condensación atelectásico, que compromete segmento anterior del lóbulo superior e inferior derechos y lóbulo medio, con importante ascenso del hemidiafragma ipsilateral. Opacidades parcheadas en vidrio esmerilado ambos campos pulmonares, en contexto de imágenes en espiración. No se identifican nódulos pulmonares descritos en examen previo Bandas atelectásicas subsegmentarias en la língula y base campo pulmonar izquierdo. Bronquios subsegmentarios con menor representación distal, los cuales presentan contenido denso en su lumen. El resto del árbol bronquial impresiona permeable Reservorio de catéter en hemitórax superior izquierdo con extremo insinuado en vena cava superior. Resto del estudio sin cambios significativos

IMPRESIÓN:
Examen sin evidencias de tromboembolismo pulmonar en estas condiciones. Atelectása que compromete parcialmente lóbulo superior derecho y se extiende lóbulo inferior ipsilateral y lóbulo medio Dilatación del tronco arteria pulmonar, que puede corresponder a algunos signos de hipertensión pulmonar Adenopatías mediastínicas y subcarinales. Resto del estudio sin cambios significativos